Tomografía computada de tórax
Descripción de hallazgos: Árbol tráqueo-bronquial principal permeable. Grandes vasos mediastínicos de trayecto y calibre normal. Esófago distendido, con contenido líquido en su interior. Pulmones bien insuflados, sin imágenes de condensación ni nódulos. Pleura y pericardio normales. No se observa derrame pleural. No se observa linfonodos mediastínicos aumentados de tamaño. Corazón de tamaño normal.
Impresión: Examen sin signos de diseminación intratorácica de su enfermedad de base.